Informe de TC de tórax

Hallazgos:
Sospecha de tromboembolismo pulmonar, postoperatorio reciente, tabaquismo. Hallazgos. Adecuado contraste de la arteria pulmonar. Defectos de llenado centrales y dilatación en ramas de la arteria pulmonar para los segmentos anterior y posterior del lóbulo superior derecho, del lóbulo medio, anterior y apicoposterior del lóbulo superior izquierdo, língula, compatibles con trombos, con extensión ramas subsegmentarias. Tronco de la arteria pulmonar dilatado, mide 31 mm, la relación arteria pulmonar /aorta es mayor de 1. Cámaras cardíacas de tamaño conservado. No se observa derrame pericárdico. Leve derrame pleural izquierdo. No se observaron adenopatías mediastínicas. Aumento difuso de tamaño la glándula tiroides. Vía aérea principal permeable. Atelectasia de gran parte de los lóbulos inferiores. No se observa focos de condensación. Algunas densidades micronodulares centrolobulillares periféricas en los lóbulos superiores, posiblemente bronquiolitis respiratoria en relación con hábito tabáquico. Trazas de enfisema pulmonar centroacinar. Sin lesiones óseas de carácter agresivo. Lesión focal hepática de 18 mm en el segmento IV, posiblemente quiste.

Impresión:
Tromboembolismo pulmonar segmentario y subsegmentario bilateral de aspecto agudo. Leve dilatación de la arteria pulmonar, pudiera reflejar sobrecarga derecha inicial. Atelectasia de lóbulos inferiores. Bocio.